Descripción de hallazgos: Vía aérea principal permeable. Imagen aérea adyacente al aspecto posterolateral derecho de la tráquea cervical de aproximadamente 10 mm, que impresiona corresponder a un traqueocele. No se observa focos de condensación. Tres nódulos calcificados pulmonares derechos, de hasta 3 mm, benignos. No se observa derrame pleural ni neumotórax. Grandes vasos mediastínicos de trayecto y calibre conservados. Corazón de tamaño normal, con calcificaciones en el plano regular aórtico. No se observa linfonodos mediastínicos aumentados de tamaño.
Impresión: Examen sin hallazgos significativos.